TC de tórax

Hallazgos:
Árbol traqueo-bronquial principal permeable. Bronquiectasias cilíndricas en el lóbulo inferior derecho, el que se encuentra disminuido de volumen. Leve enfisema pulmonar paraseptal. Ha aparecido un foco de condensación periférico en el segmento posterior del lóbulo superior derecho y ha desaparecido el vidrio esmerilado del lóbulo superior izquierdo. También prácticamente se ha resuelto por completo los focos de relleno alveolar del lóbulo inferior derecho, persistiendo vidrio esmerilado difuso en dicho lóbulo y un pequeño foco de relleno alveolar periférico basal anterior. No se observa nódulos sospechosos. Superficies pleurales y pericardio sin alteraciones. Corazón de tamaño normal. Grandes vasos mediastínicos de trayecto y calibre normales. Calcificaciones parietales aórticas y en el origen de los troncos supraaórticos. Adenopatía paratraqueal inferior derecha, subcarinal e hiliares derechas de 15 mm, pequeñas adenopatías paratraqueales superiores derechas, paraaórticas e hiliares izquierdas de hasta 10 mm, no ha presentado cambios significativos. Gran hernia hiatal paraesofágica, con ascenso de fondo y cuerpo del estómago, el que impresiona volvulado en sentido órgano axial, además de ascenso al tórax de colon transverso y tejido adiposo. Esqueleto torácico sin lesiones. Imagen focal hipodensa hepática de 12 mm en el segmento VII, inespecífica. Calcificaciones esplénicas, posiblemente granulomas.

Impresión:
Aparición de pequeño foco de condensación en el lóbulo superior derecho. Resolución casi completa del foco de condensación del LID y del vidrio esmerilado del LSI. Atelectasia parcial del lóbulo inferior derecho. Bronquiectasias cilíndricas basales derechas. Adenopatías hiliares y mediastínicas, sin cambios. Gran hernia hiatal, según lo descrito. Leve enfisema pulmonar. Ateromatosis aórtica.